TOMOGRAFÍA COMPUTADA DE TÓRAX

HALLAZGOS:
Árbol traqueo-bronquial principal permeable. No se observa condensación. No se identifica nódulos pulmonares mayores de 4 mm. Pequeño nódulo pulmonar de 2 mm (imagen 207) en segmento anteromedial del lóbulo inferior izquierdo. Nódulo pulmonar izquierdo calcificado benigno. Leve enfisema centrolobulillar y paraseptal de predominio lóbulos superiores. Pericardio sin alteraciones significativas. No se observa derrame pleural. Grandes vasos mediastínicos de trayecto y calibre conservado. Placas ateromatosas calcificadas en aorta, con escasas en porción ascendente y arco. Pequeñas placas cálcicas en origen de vasos supraaórticos. Corazón de tamaño normal. Extensas calcificaciones en vasos coronarios. No se observan adenopatías mediastínicas. Esqueleto torácico sin lesiones de aspecto infiltrativo ni destructiva evidentes. Contenido denso en vesícula biliar.

IMPRESIÓN:
Leve enfisema pulmonar. Ateromatosis aortocoronaria y de vasos supraaórticos.